TC de tórax
Hallazgos: Vía aérea principal permeable. Área de vidrio esmerilado asociado a engrosamiento septal y liso en los segmentos basal posterior y lateral del lóbulo inferior derecho. Bronquiectasias asociadas a banda parenquimatosas apical del lóbulo superior derecho aspecto cicatricial. No observo nódulos pulmonares sospechosos. Leve derrame pericárdico. Superficies pleurales sin alteraciones. Principales vasos mediastínicos de trayecto y calibre normales. El tronco de la arteria pulmonar mide 26 milímetros. Adenopatías hiliares bilaterales de hasta 16 mm a derecha y 20 mm de izquierda, se identifican otras adenopatías que impresionan confluentes, subcarinales y paratraqueal derecha de 13 mm. Corazón de tamaño normal. No observo lesiones óseas traumáticas ni destructivas del esqueleto visualizado.
Impresión diagnóstica: Numerosas adenopatías mediastínicas bilaterales, algunas de ellas confluentes, que pueden estar en contexto de un sindrome linfoproliferativo. Área de vidrio esmerilado y engrosamiento septal del lóbulo inferior derecho, que si bien inespecifico, puede corresponder a ectasia linfatica, compromiso linfoproliferativo o menos probable un proceso inflamatorio - Infeccioso en evolucion.. Bronquiectasias y banda parenquimatosa en el lóbulo superior derecho de aspecto cicatricial. Leve derrame pericárdico.